TOMOGRAFÍA COMPUTADA DE TÓRAX
DESCRIPCIÓN DE HALLAZGOS: Árbol traqueo bronquial principal permeable. No se observa imágenes de condensación. Pequeña opacidad nodular subpleural en el lóbulo superior derecho (imagen 111) de 3 mm con aspecto de linfonodo intrapulmonar. Pequeño nódulo calcificado en el segmento superior del lóbulo inferior derecho, benigno. No se observa nódulos pulmonares mayores de 4 mm. Superficie pleural y pericárdico sin alteraciones. Leve aumento de tamaño de la aurícula izquierda. Grandes vasos mediastínicos de calibre y trayecto conservados. No se observa adenopatías mediastínicas. Esqueleto torácico sin lesiones de aspecto agresivo.
IMPRESIÓN: Sin evidencias de diseminación secundaria.